Informe de TC de tórax

Descripción de hallazgos:
Aorta torácica de calibre normal en todos sus segmentos visualizados, con calibre máximo 39 mm en segmento ascendente. Presenta leve a moderada ateromatosis mixta en aorta. No se identifican imágenes sugerentes de flap de disección, aneurismas, hematomas intramurales ni estenosis significativa. Troncos supraaórticos permeables y de calibre conservado. Como variante anatómica la AC común izquierda se origina el tronco arterioso braquiocefálico. Presentan leve cantidad placas ateromatosas mixtas en sus orígenes. Troncos coronarios permeables en sus tercios proximales evaluables. Tenues calcificaciones coronarias. Corazón de tamaño normal. Dispositivo tipo Amplatzer en el plano interauricular. Tronco de la arteria pulmonar de calibre normal. No se observa derrame pericárdico. Superficies pleurales sin alteraciones. No identifico adenopatías mediastínicas. Parénquima pulmonar sin imágenes de condensación ni nódulos pulmonares mayores de 5 mm. Opacidades atelectásicas bibasales. Vía aérea central permeable. Engrosamiento bronquial difuso. Esqueleto torácico sin lesiones agresivas evidentes. Hernia hiatal con ascenso de tejido adiposo, sin signos de complicación.

Impresión:
Ateromatosis aortocoronaria y de vasos supraaórticos. Hernia hiatal.